Hallazgos:
Árbol traqueo-bronquial principal permeable. No se observa imágenes de condensación. Múltiples nódulos pulmonares sólidos bilaterales, los cuales presentan en su mayoría disminución de tamaño. A modo de ejemplo: nódulo pulmonar del segmento anteromedial del lóbulo inferior izquierdo mide actualmente de 15 mm (Imagen 255) y antes medía 17 mm , el nódulo subpleural del lóbulo superior derecho mide 13mm (imagen 151, antes medía 16 mm), nódulo del segmento basal anterior del lóbulo inferior derecho de 6 mm (imagen 226, antes medía 8 mm), etc.. Se observa además tendencia a la cavitación de algunos de los nódulos de mayor tamaño, en particular los ubicados en el segmento basal anterior del lóbulo inferior derecho de 19 mm (Imagen 207) y que antes medía 21mm) , y a izquierda en el segmento lingular superior, de 19 mm (Imagen 14) el cual permanece de similar tamaño. Este último en el control actual se asocia la presencia de áreas de opacidad en vidrio esmerilado circundante. No han aparecido nuevos nódulos pulmonares sospechosos. Pericardio sin alteraciones. No se observa derrame pleural.. Corazón de tamaño normal. Grandes vasos mediastínicos de trayecto y calibre normales. No se observa linfonodos mediastínicos aumentados de tamaño. Esqueleto torácico sin lesiones traumáticas ni infiltrativas. Reservorio de quimioterapia en región pectoral derecha con catéter con extremo distal en vena cava superior.

Impresión:
Tendencia a la disminución de tamaño de los nódulos pulmonares sólidos bilaterales que se controlan, algunos de ellos con evolución a la cavitación. Foco de vidrio esmerilado adyacente a un nódulo del lóbulo superior izquierdo que puede corresponder a un pequeño sangrado perilesional o cambios inflamatorios No han aparecido nuevos nódulos pulmonares sospechosos.